Tomografía computada de tórax
Hallazgos: Sepsis de foco no precisado, daño hepático crónico, enfermedad renal crónica. Hallazgos. Vía aérea principal permeable. Engrosamiento difuso de las paredes bronquiales y tapones hipodensos en bronquios de los lóbulos inferiores. Focos de condensación que comprometen los segmentos posterior del lóbulo superior derecho, la región central del lóbulo medio y língula, el segmento basal posterior del lóbulo inferior izquierdo y gran parte del lóbulo inferior derecho. Además se observa focos de vidrio esmerilado con engrosamiento septal en la periferia de los lóbulos superiores y nódulos centrolobulillares algunos con morfología en "árbol en brote" en brote en el lóbulo superior derecho, segmento superior del lóbulo inferior izquierdo y rodeando los focos del lóbulo inferior derecho. No se observa derrame pleural. Grandes vasos mediastínicos de calibre normal. Calcificaciones parietales de la aorta. Corazón de tamaño normal, no se observa derrame pericárdico. Calcificaciones en arterias coronarias. Sonda enteral avanzada abdomen. No se observa adenopatías. Calcificaciones pequeñas tiroideas. Calcificación de 9 mm adyacente al pilar diafragmático derecho, inespecífica. Aerobilia. Signos de daño hepático crónico y dilatación de los vasos del hilio esplénico. Sin lesiones óseas de carácter agresivo. Acuñamiento de cuerpo vertebral lumbar. Fracturas con signos de consolidación en evolución de arcos costales anteriores bilaterales.
Impresión diagnóstica: Hallazgos compatibles con neumonía multifocal. Ateromatosis aortocoronaria.